Tomografía computada de tórax

Hallazgos:
El árbol traqueo bronquial principal se observa permeable. No se observa foco de condensación u otras imágenes pulmonares de aspecto patológico. En la base en el sector basal y posterior izquierdo se observa una opacidad marginal con aspecto de engrosamiento pleural. Dos imágenes similares sugerentes de engrosamiento pleural se identifican en la superficie diafragmatica izquierda. Grandes vasos mediastínicos sin alteraciones significativas. Placa ateromatosa calcificada aislada en aorta descendente proximal. Calcificaciones en el plano de válvula mitral. Cámara cardiaca de tamaño discretamente aumentada de tamaño. No se observa derrame pericárdico.